Informe de TC de tórax

Descripción de hallazgos:
Aorta torácica de calibre y trayecto conservados en todos sus segmentos. Tronco de la arteria pulmonar de 26 mm de diámetro. Corazón de tamaño normal. Leve derrame pericárdico, de menor cuantía que estudio previo Linfonodos mediastínicos de tamaño normal. Actualmente no se identifica derrame pleural. Árbol traqueo-bronquial principal permeable. Atelectasias subsegmentarias bilaterales de los segmentos pulmonares dependientes. Regresión completa de la condensación atelectásica basal posterior izquierda. No se aprecia imágenes de condensación ni nódulos. Esqueleto torácico sin lesiones traumáticas ni destructivas evidentes. Pequeña hernia hiatal por deslizamiento. Persiste sin cambios significativos los hallazgos descritos en relación al marcapasos pectoral izquierdo, el cual presenta electrodos en aurícula y dos en el ventrículo derecho, uno a la altura del tracto de salida y otro en la región apical, este último sobrepasa el límite de la pared ventricular y se posiciona adyacente a la pared torácica.

Impresión:
Electrodo de marcapasos que traspasa la pared anterior del VD. Leve derrame pericárdico, de menor cuantía que en estudio previo. Pequeña hernia hiatal por deslizamiento.